Informe de TC de tórax
Hallazgos: Condensación de ambos lóbulos inferiores, língula y región posterior en el lóbulo superior izquierdo. El lumen del bronquio para el lóbulo inferior izquierdo se observa ocupado por secreciones lo que se asocia broncograma mucoso. Leve derrame pleural bilateral, no loculado. Enfisema pulmonar. Bula apical derecha de 1.8 cm. Grandes vasos de configuración y calibre conservado. Corazón de tamaño normal. No se observa derrame pericárdico. Vía venosa con extremo en vena cava. Tubo traqueal bien situado. Fracturas costales izquierdas y de la escápula de este mismo lado, antiguas.
Impresión: Condensación de lóbulos inferiores, língula y región posterior del lóbulo superior izquierdo. Leve derrame pleural bilateral. Enfisema pulmonar.